INFORME DE TC DE TÓRAX
HALLAZGOS: Árbol traqueo-bronquial principal permeable. No se observa imágenes de condensación ni nódulos sospechosos. Pequeño nódulo poligonal de 4 mm en el segmento basal lateral del lóbulo inferior izquierdo, con características de linfonodo intraparenquimatoso, benigno. Finas bandas atelectásicas bibasales y lingular. Superficies pleurales y pericardio sin alteraciones. Corazón de tamaño normal. Grandes vasos mediastínicos de calibre y trayecto conservados. Leve dilatación de la aorta ascendente que mide 41 mm de diámetro. Algunas placas de calcio en la pared aórtica y arterias coronarias. No se identifican linfonodos mediastínicos mayores de 10 mm. Fracturas costales consolidadas bilaterales. No se observan lesiones óseas infiltrativas ni destructivas. Atrofia renal bilateral.
IMPRESIÓN DIAGNÓSTICA: Bandas atelectásicas bibasales. Dilatación de aorta ascendente.